INFORME DE TC DE TÓRAX

HALLAZGOS:
Árbol traqueo-bronquial principal permeable. Atelectasias pasivas subsegmentarias basales izquierdas. Han aparecido algunos focos de vidrio esmerilado peribroncovasculares en el LSD y lingulares. Leve engrosamiento del insterticio interlobulillar hacia las bases. Mínimo derrame pleural a izquierda. No se observa derrame pleural a derecha. Corazón de tamaño normal. Leve derrame pericárdico. Grandes vasos mediastínicos de trayecto y calibre normales. El tronco de la arteria pulmonar mide hasta 29 mm. Adenopatía paracardiaca de 9 mm y periesofágica de 10 mm, cada una en sus diámetros menores, sin cambios. Fractura del octavo arco costal derecho a nivel de la línea media axilar, de aspecto antiguo.

IMPRESIÓN:
Signos de edema pulmonar. Opacidades en vidrio esmerilado peribroncovasculares de predominio en lóbulo superior derecho, que puede estar en el mismo contexto de edema o corresponder a focos inflamatorios-infecciosos. Mínimo derrame pleural izquierdo con atelectasias pasivas basales izquierdas. Adenopatías paracardiaca y periesofágica, sin cambios.